TC de tórax
Hallazgos: Tráquea y bronquios principales permeables. Pulmones bien insuflados, no se observa imágenes de condensación ni nódulos sospechosos. Pequeño nódulo de 3 mm en el segmento apical del lóbulo superior derecho (imagen 68), inespecífico. Leve enfisema paraseptal apical. Superficies pleurales y pericardio sin alteraciones. Corazón de tamaño normal. Grandes vasos mediastínicos de trayecto y calibre normal. Ateromatosis calcificada de aorta y vasos supraórticos. Estenosis proximal menor de un 50% de arteria subclavia izquierda, sin compromiso de la arteria vertebral. No se observa linfonodos mediastínicos mayores de 10 mm. Esqueleto torácico sin lesiones óseas traumáticas ni destructivas.
Impresión: Leve enfisema pulmonar. Ateromatosis aórtica y de vasos supraórticos.